TC de tórax
Hallazgos: Árbol traqueo-bronquial principal permeable. No se observan imágenes de condensación ni nódulos sospechosos. Superficies pleurales y pericardio sin alteraciones. Corazón de tamaño normal, desviado a izquierda. Grandes vasos mediastínicos de trayecto y calibre normales. No se observan linfonodos mediastínicos aumentados de tamaño. Esqueleto torácico sin lesiones infiltrativas evidentes. Pectus excavatum, con indice de Haller de 4.26 y tilt de 30°, con inclinación a derecha. Puente óseo entre el 5to y 6to arco costal izquierdos. Glándula tiroides difusamente aumentada de tamaño, con pequeños nódulos bilaterales.
Impresión: Pectus excavatum severo.